Informe de TC de tórax

Hallazgos:
Vía aérea principal permeable. No se observa focos de condensación. Pequeños nódulos pulmonares periféricos bilaterales de hasta 4 mm. No se observa nódulos pulmonares sospechosos. Banda atelectásica lingular. Tenue vidrio esmerilado perihiliar de aspecto congestivo. Leve derrame pleural bilateral, mayor a izquierda. Grandes vasos mediastínicos permeables y de calibre conservado. Calcificaciones parietales aórticas. Corazón de tamaño normal. Extensas calcificaciones en arterias coronarias. Hernia hiatal por deslizamiento. Linfonodos mediastínicos de tamaño normal. Leve aumento de tamaño de algunos linfonodos axilares derechos, con leve aumento de densidad del tejido adiposo circundante. Esqueleto torácico sin lesiones destructivas.

Impresión:
Leve derrame pleural bilateral mayor a izquierda. Pequeños nódulos pulmonares bilaterales de naturaleza indeterminada. Pequeñas adenopatías axilares derechas. Ateromatosis aortocoronaria. Hernia hiatal.